Hallazgos:
Vía aérea principal permeable. No se observan imágenes de condensación ni nódulos sospechosos. Escasas densidades centrolobulillares en LSD, LID y língula posiblemente por impactación mucosa de vía aérea periférica. No se observa derrame pleural . Corazón de tamaño normal. Ateromatosis cálcica de vasos coronarios. Grandes vasos mediastínicos de calibre normal. El tronco de la arteria pulmonar mide 23 mm. Ateromatosis aórtica y de vasos supraaórticos. No se identifican linfonodos mediastínicos aumentados de tamaño. Esqueleto torácico sin lesiones traumáticas ni destructivas. Colecistolitiasis. Nefrolitiasis izquierda.

Impresión diagnóstica:
Ateromatosis aortocoronaria y de vasos supraaórticos. Escasas densidades centrolobulillares sugerentes de impactación mucosa de via aérea periférica.